TC de tórax
Hallazgos: Nódulo calcificado de 3 mm. de diámetro en el segmento basal lateral del lóbulo inferior derecho. Nódulo de 3 mm. de diámetro en el segmento basal antero-medial del lóbulo inferior izquierdo. Nódulo con atención en vidrio esmerilado de 8 mm. de diámetro en el segmento ápico posterior del lóbulo superior izquierdo. Arbol tráqueo bronquial principal permeable. Estructuras vasculares mediastínicas sin alteraciones. No se observa linfonodos mediastínicos aumentados de tamaño. Cámaras cardíacas de tamaño normal. No se observa derrame pleural. Finas bandas atelectásicas en el lóbulo inferior izquierdo.
Impresión: Nódulo calcificado de aspecto benigno en el lóbulo inferior derecho. Nódulos de naturaleza indeterminada en el lóbulo inferior y lóbulo superior izquierdo. Se sugiere controlar estos últimos, particularmente el nódulo con atenuación en vidrio esmerilado.